HALLAZGOS:
Tráquea y bronquios centrales permeables. Parénquima pulmonar bien insuflado, sin imágenes de compromiso intersticial. Nódulo de 5 mm en segmento basal posterior del lóbulo inferior izquierdo (imagen 154). Nódulos de aproximadamente 3 mm subpleurales en segmento posterior del lóbulo superior derecho (imagen 89) y el segmento anteromedial de lóbulo inferior izquierdo (imagen 145). Estos nódulos descritos no han variado en forma significativa al comparar con estudio previo disponible y no se han agregado nuevos nódulos. En el mediastino no observo adenopatías. El corazón y los grandes vasos son de calibre y configuración normales. No hay derrame pleural ni pericárdico. El esqueleto torácico no muestra lesiones sospechosas.

IMPRESIÓN DIAGNÓSTICA:
Pequeños nódulos pulmonares de aspecto indeterminado, estables desde mayo 2012.